Informe de TC de tórax

Hallazgos:
Árbol traqueobronquial principal permeable. Engrosamiento bilateral de las paredes bronquiales, especialmente de los bronquios centrales izquierdos. Extenso enfisema paraseptal y centrolobulillar bilateral, de predominio en lóbulos superiores, con bulas apicales de hasta 6.9 cm a derecha. Masa pulmonar sólida en el segmento anterior del lóbulo superior izquierdo de 48 x 40mm, de contornos parcialmente definidos y realce heterogéneo, el cual contacta íntimamente la superficie pleural adyacente, especialmente la pleura mediastínica. Pequeño nódulo de 2 mm en el segmento apicoposterior del LSI (imagen 54). Nódulos calcificados de hasta 3 mm, en los segmentos basal medial del LII y anterior del LIS, benignos. Atelectasias subsegmentarias bibasales, mayor a izquierda. Derrame pleural laminar izquierdo. Linfonodos subaórticos aumentados tamaño hasta 28 mm. Linfonodo hiliar izquierdo de 11 mm e hiliar derecho de 5 mm. Corazón de tamaño normal. No se observa derrame pericárdico. Calcificaciones coronarias y en plano valvular mitral. Grandes vasos mediastínicos de trayecto y calibre normales. Placas de ateroma parietales aórticas. Esqueleto torácico sin lesiones destructivas.

Impresión:
Masa pulmonar del lóbulo superior izquierdo de aspecto neoplásico, asociada a adenopatías mediastínicas e hiliares ipsilaterales. Derrame pleural laminar izquierdo. Extenso enfisema pulmonar bufoso. Ateromatosis aortocoronaria.